Hallazgos: Tubo traqueal a 12 mm de la carina, en posición baja. Árbol traqueobronquial principal permeable. Disminución del derrame pleural bilateral actualmente de leve a moderada cuantía, con densidad líquida y sin signos de loculación. Resolución significativa del compromiso atelectásico de ambos lóbulos inferiores, persistiendo sólo algunas bandas subsegmentarias basales. Engrosamiento pleuroparenquimatoso en el segmento apical del lóbulo superior derecho y el segmento apicoposterior de lóbulo superior izquierdo, sin cambios. No se han agregado linfonodos mediastínicos mayores de 10 mm. Persiste el trombo en la rama de la arteria pulmonar para la língula, sin cambios significativos. No se han agregado nuevos defectos de llene en este estudio no dirigido. Grandes vasos mediastínicos de calibre conservado. Tronco pulmonar de 25 mm de diámetro. Leve ateromatosis cálcica aórtica. Corazón de tamaño normal. Pericardio fino. Dilatación del esófago. Sonda enteral cursando con esófago torácico avanzada al abdomen.
Impresión: Leve a moderado derrame pleural bilateral, que ha disminuido. Resolución significativa del compromiso atelectásico de los lóbulos inferiores. Resto del estudio sin nuevos hallazgos.